TC de tórax
Hallazgos: Árbol traqueo-bronquial principal permeable. . Retículo intralobulillar en el aspecto posterior de ambos lóbulos inferiores, inespecífico. Nódulos calcificados de 3 mm en el segmento medial del lóbulo medio (imagen 102), y de 4 mm en el segmento basal posterior del lóbulo inferior derecho imagen 119), benignos. No se observan imágenes de condensación. Superficies pleurales y pericardio sin alteraciones. Corazón de tamaño normal. Calcificaciones coronarias . Grandes vasos mediastínicos de trayecto y calibre normales. Ateromatosis cálcica aórtica y de vasos supra aórticos. No se observan linfonodos mediastínicos aumentados de tamaño. Fenómenos degenerativos en columna dorsal. Secuela de fractura en el arco anterior de la cuarta y quinta costilla derecha. Hernia diafragmática posterior derecha de 38 mm, con contenido adiposo.
Impresión: Retículo intralobulillar en el aspecto posterior de ambos lóbulos inferiores, inespecífico, esperables para la edad de la paciente. Ateromatosis aorto coronaria y de vasos supra aórticos. Hernia diafragmática posterior derecha.